TC de tórax

Hallazgos:
Árbol traqueo-bronquial principal permeable. Resolución de las opacidades lineales y en vidrio esmerilado del lóbulo superior derecho. Persisten escasos pequeñas opacidades nodulares en vidrio esmerilado en ápices pulmonares menores de 5mm (imágenes 76, 98 y 100). No se aprecian focos de condensación. Algunas bandas parenquimatosas subpleurales en ambas bases, que se reducen parcialmente con el prono, inespecíficas. No se observa derrame pleural ni pericárdico. Corazón de tamaño normal. Grandes vasos mediastínicos de trayecto y calibre normales. Linfonodos mediastínicos e hiliares menores de 10 mm. Reservorio de quimioterapia en región pectoral derecha, con extremo distal de catéter en unión cavo-atrial. Esqueleto torácico sin lesiones destructivas evidentes. Glándula tiroides con nódulos hipodensos de hasta 16 mm en lóbulo derecho y una pequeña calcificación en lóbulo izquierdo.

Impresión:
Resolución de las opacidades pulmonares del LSD. Persisten escasas opacidades nodulares en vidrio esmeilado, inespecíficas. Nódulos tiroideos. Resto del estudio sin cambios.